INFORME DE TC DE TÓRAX

HALLAZGOS:
Tronco de arteria pulmonar de calibre normal. Adecuada permeabilidad de las ramas intrapulmonares sin evidencia de tromboembolismo. No observo dilatación de VD. Aorta torácica de calibre normal y sin evidencias de disección ni hematoma mural. Tráquea y bronquios principales permeables, valoración del parénquima pulmonar limitada por artefacto de movimiento respiratorio, en esta condiciones se reconoce foco de relleno alveolar parcial hacia el lóbulo superior izquierdo. Impactación mucosa parcial en bronquio segmentario del lóbulo inferior derecho. Atelectasia pasiva parcial de segmentos basales de ambos lóbulos inferiores. Derrame pleural bilateral de leve cuantía.

IMPRESIÓN DIAGNÓSTICA:
Examen negativo para tromboembolismo pulmonar. Focos de relleno alveolar parcial lóbulo superior izquierdo. Leve derrame pleural bilateral. Impactación mucosa bronquial.